Hallazgos: Árbol tráqueo-bronquial principal permeable. Grandes vasos mediastínicos de trayecto y calibre normales. Atelectasia parcial de los lóbulos inferiores, mayor a izquierda y atelectasia subsegmentaria en territorio de la língula Derrame pleural bilateral moderado, con densidad de líquido. No se observa linfonodos mediastínicos aumentados de tamaño. Corazón de tamaño normal, con presencia de válvula protésica mitral. Electrodos de estimulación epicárdicos. Derrame pericárdico leve. Signos de cirugía de revascularización miocárdica. Moderada cantidad de líquido y contenido denso en mediastino anterior izquierdo. Alambres de cerclaje esternal continuos, con contacto de la tercera asa con el VD. Esteatosis hepática difusa. Posible nódulo suprarrenal izquierdo.
Impresión: Moderado derrame pleural bilateral. Atelectasia parcial de los lóbulos inferiores. Derrame pericárdico leve. Contenido líquido y denso en mediastino anterior izquierdo, posiblemente cambios postquirúrgicos.